TOMOGRAFÍA COMPUTADA DE TÓRAX

HALLAZGOS:
Tráquea y bronquios principales permeables. No se identifican focos de condensación ni nódulos de aspecto sospechoso. Tenue foco en vidrio esmerilado en lóbulo superior derecho y otros dos pequeños focos en segmento superior del lóbulo inferior derecho (imágenes 126, 209 y 214 respectivamente), el mayor de hasta 16 mm. Bases pulmonares sin alteraciones significativas en control actual. Pequeño quiste aéreo de 6 mm y pared imperceptible basal derecho, inespecífico. Grandes vasos mediastínicos de calibre normal. Como variante anatómica la arteria carótida común izquierda nace del tronco arterioso braquiocefálico. Aorta torácica de calibre normal en todos sus segmentos, con pequeñas calcificaciones en el arco. Tronco de la arteria pulmonar de calibre normal Corazón de tamaño normal. Tenues calcificaciones en vasos coronarios. No identifico adenopatías mediastínicas ni hiliares. Esqueleto torácico sin lesiones infiltrativas ni destructivas evidentes. Cambios postquirúrgicos de la unión gastroesofágica.

IMPRESIÓN DIAGNÓSTICA:
Examen sin evidencia de diseminación de primario conocido. Pequeños focos de opacidad en vidrio esmerilado, de posible origen inflamatorio infeccioso. Ateromatosis aortocoronaria.